Hallazgos: Árbol traqueo-bronquial principal permeable. Escasas secreciones traqueales móviles. Han aparecido extensas áreas de vidrio esmerilado parcheadas en ambos pulmones, con engrosamiento septal liso en patrón de empedrado. Persisten focos de condensación descritos y se han agregado pequeños focos periféricos en ambos lóbulos inferiores y una condensación peribroncovascular en el LSD. Enfisema paraseptal sustancial y centrilobular confluente, sin cambios. Derrame pleural derecho loculado, de menor cuantía, aún con niveles hidroaéreos. Grandes vasos mediastínicos de calibre normal. Ateromatosis aórtica. Corazón de tamaño normal. Mínimo derrame pericárdico. Persisten las adenopatías paratraqueales inferiores, prevasculares, paraaórticas e hiliares derechas y pericardiofrénicas, de similar tamaño. No se han agregado lesiones de aspecto agresivo en el esqueleto torácico. Vía venosa yugular derecha con extremo distal en vena cava superior. Leve cantidad de líquido peritoneal perihepático derecho y en el receso hepatorrenal, parcialmente visible en los cortes más caudales del estudio.
Impresión: Aparición de extensas áreas de vidrio esmerilado multifocales, concordante con el antecedente de covid19. Hidroneumotórax derecho de leve menor cuantía. Derrame pericárdico mínimo. Ascitis. Resto de estudio sin nuevos hallazgos significativos a consignar.